TC de tórax

Hallazgos:
Tráquea permeable. Asimetría de las cuerdas vocales, con un engrosamiento nodular de 4 mm de espesor a derecha. Engrosamiento parietal nodular del bronquio para el segmento anterior del lóbulo superior derecho, con disminución del calibre del lumen y algunos nódulos endoluminales aproximadamente 5 mm. Cambios actínicos en el segmento apical del lóbulo superior derecho. El nódulo pulmonar sólido del segmento anterior del lóbulo superior derecho ha aumentado levemente de tamaño de 16 a 17 mm. Otro nódulo del segmento basal anterior del lóbulo inferior derecho también aumentado de 7 a 11 mm, con compromiso endobronquial. Ha aparecido un nódulo sólido peribroncovascular de 4 mm en el segmento basal posterior del lóbulo inferior derecho (imagen 202). Varios otros nódulos sólidos bilaterales no mayores de 5 mm. No se observa derrame pleural. Grandes vasos mediastínicos permeables. Corazón de tamaño normal. Leve derrame pericárdico. Tejido con densidad partes blandas que compromete los hilios pulmonares, a derecha con extensión al mediastino y en el lóbulo inferior izquierdo ha aumentado de tamaño, así como también ha aumentado el engrosamiento septal y el compromiso endobronquial de dicho lóbulo y la atelectasia del segmento basal anteromedial. Disminución de tamaño de la adenopatía subcarinal, mide 9 mm y medía 15 mm y de las adenopatías cervicales inferiores izquierdas de 25 a 17 mm. Adenopatía periesofágica alta de 11 mm, que previamente medía 7 mm (imagen 90, serie 2). Leve engrosamiento septal liso pulmonar bilateral, no evidente que en examen previo. Aumento de compromiso osteoblástico difuso del esqueleto torácico, sin fracturas. Menor volumen y densidad heterogénea del lóbulo tiroideo derecho.

Impresión:
Aumento de tamaño y número de nódulos pulmonares bilaterales y del tejido de partes blandas hiliar del lóbulo inferior izquierdo. Signos de linfangitis carcinomatosa del lóbulo inferior izquierdo. Disminución de tamaño de adenopatías cervicales inferiores y subcarinales y aumento de tamaño de adenopatía periesofágica. Leve derrame pericárdico. Asimetría nodular de cuerda vocal derecha, inespecífica, que se sugiere valorar dirigidamente. Compromiso osteoblástico difuso, mayor que en examen previo.